TC de tórax
Hallazgos: En el segmento apical del lóbulo superior derecho se visualiza un nódulo redondeado, bien delimitado, de 1,4 cm de diámetro, de muy baja densidad, hasta menos 54 UH. Las estructuras bronquiales adyacentes se observan de características normales. No observo otros nódulos ni focos de condensación. Superficies pleurales sin alteración. En el mediastino los grandes vasos son de configuración y calibre normal. No se observan linfonodos hiliares o mediastínicos aumentados de tamaño. Pequeño traqueocele derecho.
Impresión: Nódulo pulmonar apical derecho de naturaleza indeterminada, que pudiera corresponder a una lesión infecciosa. Esta lesión no estaba presente en exámenes anteriores.